TC de tórax

Hallazgos:
Tráquea y bronquios principales permeables. Nódulo subsólido de 5 mm en el segmento anterior del lóbulo superior izquierdo (imagen 158) y nódulo sólido de 6 mm en el segmento basal anteromedial del lóbulo inferior izquierdo (imagen 263), sin cambios. No han aparecido nuevos nódulos ni focos de condensación. Superficies pleurales sin alteraciones. Corazón de tamaño normal. Pericardio fino. Grandes vasos mediastínicos de trayecto y calibre normal. Leve ateromatosis aórtica. No se observa linfonodos aumentados de tamaño. Esqueleto torácico sin lesiones traumáticas ni destructivas.

Impresión:
Pequeños nódulos pulmonares izquierdos, sin cambios. Leve ateromatosis aórtica.